Informe de TC de tórax

Hallazgos:
No se observan defectos de llene en el árbol arterial pulmonar compatibles con trombos. Tronco de la arteria pulmonar de 30 mm de diámetro. Corazón aumentado de tamaño a expensas del ventrículo izquierdo, con relación VD/VI < 1. Grandes vasos mediastínicos sin alteraciones. Linfonodos paratraqueales inferiores derechos, subcarinales e hiliares derechos aumentados de tamaño de hasta 14mm de diámetro menor. Leve derrame pericárdico. Superficies pleurales sin alteraciones. Árbol traqueo-bronquial principal permeable. Se observan multiples nódulos bilaterales de distribución centrolobulillar, algunos de ellos en vidrio esmerilado, asociado a engrosamiento de la pared bronquial. Esqueleto torácico sin lesiones traumáticas ni infiltrativas evidentes.

Impresión diagnóstica:
Examen sin evidencias de tromboembolismo pulmonar. Múltiples nódulos bilaterales de distribución centrolobulillar que puede estar en contexto de congestión pulmonar o ser de origen inflamatorio-infeccioso entre otras posibilidades. Corazón aumentado de tamaño. Leve derrame pericárdico. Tronco de la arteria pulmonar levemente aumentado de calibre. Linfonodos mediastínicos aumentados de tamaño.